Informe de TC de tórax

Hallazgos:
Examen técnicamente adecuado, con buena opacificación de la arteria pulmonar y sus ramas. No se observan defectos de llene en el árbol arterial pulmonar compatibles con trombos. Tronco de la arteria pulmonar de 26 mm de diámetro. Aorta ascendente 32 mm y descendente 26 mm. Cámaras cardiacas de tamaño levemente aumentadas, con relación VD/VI < 1. Leve derrame pericárdico. Árbol traqueo-bronquial principal permeable. Condensación y atelectasia parcial del lóbulo inferior izquierdo. Imágenes pequeñas de relleno alveolar en el lóbulo inferior derecho. Derrame pleural leve izquierdo. No se observan linfonodos mediastínicos aumentados de tamaño.

Impresión diagnóstica:
Examen sin evidencias de tromboembolismo pulmonar. Condensación lóbulo inferior izquierdo. Derrame pleural leve izquierdo. Cardiomegalia. Leve derrame pericárdico.